TOMOGRAFÍA COMPUTADA DE TÓRAX
HALLAZGOS: Examen técnicamente limitado por hábito corporal de la paciente, con Irregular opacificación de la arteria pulmonar y sus ramas. No se observan defectos de llene en el árbol arterial pulmonar . Tronco de la arteria pulmonar de 30 mm de diámetro. Aumento global del tamaño cardíaco, con relación VD/VI < 1. Grandes vasos mediastínicos sin alteraciones. No se observan linfonodos mediastínicos aumentados de tamaño. No se observa derrame pleural ni pericárdico. Árbol traqueo-bronquial principal permeable. Focos de atenuación en vidrio esmerilado parcheado, bilaterales, más confluentes y condensantes hacia las bases, de predominio peribroncovascular, con compromiso más evidente en el lóbulo inferior derecho. Atelectasias subsegmentarias en ambas bases Esqueleto torácico sin lesiones traumáticas ni destructivas.
IMPRESIÓN: Focos de atenuación en vidrio esmerilado y de relleno alveolar, de aspecto inflamatorio - Infecciosos. Leve dilatación del tronco de la arteria pulmonar, que puede estar en contexto de hipertensión pulmonar, sin cambios en comparación con estudio previo. Cardiomegalia. Examen técnicamente limitado por hábito corporal de la paciente, con Irregular opacificación de la arteria pulmonar y sus ramas.